Tomografía computada de tórax
Hallazgos: Vía aérea principal permeable. No se observa imágenes de condensación. Imágenes micronodulares en la periferia de ambos campos pulmonares, mayor en el lóbulo superior derecho y algunos nódulos pulmonares bilaterales, el mayor de 4 mm en el segmento apicoposterior del lóbulo superior izquierdo. No se observa derrame pleural ni neumotórax. Grandes vasos mediastínicos permeables, con algunas placas de ateromas parietales aórticas y en troncos supraaórticos. El tronco de la arteria pulmonar mide aproximadamente 32 mm. Corazón de tamaño conservado. Linfonodos mediastínicos paratraqueales, subaórticos e hiliares izquierdos levemente aumentados de tamaño, de menos de 10 mm. Imágenes densas en la cabeza humeral derecha, inespecíficas.
Impresión: Linfonodos mediastínicos e hiliares izquierdo levemente aumentados de tamaño. Pequeños nódulos y opacidades nodulares bilaterales de naturaleza indeterminada. Aumento de calibre del tronco de la arteria pulmonar. Ateromatosis cálcica aórtica y de troncos supraaórticos.